Tomografía computada de tórax

Descripción de hallazgos:
Glándula tiroides aumentada de tamaño, identificando en el lóbulo tiroideo izquierdo un nódulo hipodenso con calcificación parietal de 36 mm de diámetro axial mayor. Árbol traqueobronquial permeable. Pulmones sin imágenes de condensación ni nódulos sospechosos. No se observa derrame pleural. Pericardio sin alteraciones. Corazón de tamaño normal. Grandes vasos mediastínicos sin alteraciones. No se observan adenopatías mediastínicas. No se identifican lesiones de aspecto agresivo en esqueleto torácico. Lesión cistoídea de bordes escleróticos en cuerpo vertebral de T3

Impresión diagnóstica:
Bocio y nódulo tiroideo izquierdo. Resto del estudio sin hallazgos patológicos significativos.